Descripción de hallazgos:
Examen técnicamente adecuado, con buena opacificación de la arteria pulmonar y sus ramas. No se observan defectos de llene en el árbol arterial pulmonar compatibles con trombos. Tronco de la arteria pulmonar de 26 mm de diámetro. Cámaras cardiacas de tamaño conservado, con relación VD/VI < 1. Grandes vasos mediastínicos sin alteraciones. Ateromatosis cálcica aórtica. Múltiples adenopatías paratraqueales superiores e inferiores, aortopulmonar, prevasculares, cadena mamaria interna, supraclaviculares, de hasta 28 mm prevascular. Adenopatías axilares bilaterales, la mayor de 52 mm. Además se observan adenopatías paraaórticas, retrocurales, hilio esplénico e gastrohepáticas, estas últimas de mayor tamaño de hasta 35 mm. Superficies pleurales y pericardio sin alteraciones. Árbol traqueo-bronquial principal permeable. Pulmones adecuadamente insuflados. Opacidades mal definidas en lóbulo superior derecho y lingular inferior, nódulos centrolobulillares y algunas imágenes en árbol en brote en ambos lóbulos inferiores. Esqueleto torácico sin lesiones. Nódulo pulmonar sólido con broncograma aéreo de 10 mm en el segmento medial del lóbulo medio. Quiste pulmonar de 29 mm en el segmento anteromedial del lóbulo inferior izquierdo. Atelectasias subsegmentarias bibasales.

Impresión:
Examen sin evidencias de tromboembolismo pulmonar. Múltiples adenopatías mediastínicas, supraclaviculares, axilares, retrocurales, gastrohepáticas y paraaórticas, que impresionan como primera posibilidad en el conexto de un síndrome linfoproliferativo, Los hallazgos descritos a nivel pulmonar pueden estar en el contexto de una bronquiolitis infecciosa. Nódulo pulmonar sólido en el lóbulo medio, indeterminado.